Hallazgos:
Estudio limitado movimiento respiratorio. Tubo traqueal normosituado, con extremo distal a 60 mm de la carina. Secreciones mucosas en bronquio lobar inferior izquierdo e intermedio a derecha, que determinan mayor compromiso atelectásico respecto estudio previo, actualmente con atelectasia completa de ambos lóbulos inferiores y del lóbulo medio. Escaso derrame pleural bilateral. Persiste el engrosamiento parietal bronquial bilateral difuso y las múltiples opacidades centrolobulillares nodulares visibles en segmento posterior del lóbulo superior derecho, como signos de bronquiolitis infecciosa. Enfisema centrolobulillar moderado. Pericardio sin alteraciones. Corazón aumentado de tamaño. Grandes vasos mediastínicos de trayecto y calibre normal. Ateromatosis mixta de aorta y de vasos supraaórticos. Catéter venoso de inserción periférica derecha con extremo distal en vena cava superior. No se observan linfonodos mediastínicos aumentados de tamaño. Esqueleto torácico sin lesiones traumáticas ni infiltrativas evidentes. Sonda enteral con extremo distal en antro gástrico.

Impresión diagnóstica:
Atelectasia completa de ambos lóbulos inferiores y del lóbulo medio, secundaria a secreciones mucosas que ocluyen los bronquios lobar inferior izquierdo e intermedio derecho. Resto del estudio sin cambios significativos.